Informe de TC de tórax
Descripción de hallazgos: Árbol traqueo-bronquial principal permeable. Leve engrosamiento de las paredes bronquiales. Enfisema pulmonar centrolobulillar y paraseptal de predominio de lóbulos superiores. Han disminuido los focos de relleno alveolar y el componente en vidrio esmerilado en el segmento apicoposterior del lóbulo superior izquierdo, aunque se mantienen algunos pequeños focos de condensación asociado a opacidades de árbol en brote. Disminución de los focos de relleno alveolar y atelectasia de los lóbulos inferiores, con leve engrosamiento septal y opacidades en vidrio esmerilado adyacentes. Moderado enfisema centrolobulillar, con predominio en lóbulos superiores. No se observan defectos de llene en el árbol arterial pulmonar, especialmente en la rama subsegmentaria posterior del LSD. Aunque se mantiene sin cambios el foco de condensación periférico hipodenso heterogéneo, triangular de base pleural. Leve derrame pleural bilateral, de menor cuantía. Corazón de tamaño aumentado. La relación VD/VI es menor a 1. Trombo de gran tamaño en el VI que ocupa la región apical. Pericardio sin alteraciones. El tronco de la arteria pulmonar mide 30 mm, resto de grandes vasos mediastínicos de trayecto y calibre normales. Ateromatosis calcificada aórtica y coronaria. Ganglio mediastínicos e hiliares sin cambios. Catéter subclavio derecho con extremo distal en vena cava superior. Resto del examen no presenta nuevos hallazgos significativos que consignar.
Impresión: Examen sin signos de tromboembolismo pulmonar actual. Disminución de tamaño de los focos de condensación pulmonar bilateral. Leve derrame pleural bilateral, menor que el estudio anterior. Trombo en el VI.